INFORME DE TC DE TÓRAX

DESCRIPCIÓN DE HALLAZGOS:
Vía aérea central permeable. Se observa resolución total de la mayoría de las imágenes de condensación y vidrio esmerilado vistas en el examen anterior, identificándose pequeñas bandas atelectásicas de aspecto cicatricial en las bases. Han aparecido nuevos focos de vidrio esmerilado e imágenes de árbol en brote, de ubicación azarosa, distribuidas en varios segmentos del pulmón derecho. En el segmento basal anterior del lóbulo inferior derecho se aprecian dos imágenes nodulares, no presentes en examen anterior con halo de vidrio esmerilado. No hay signos de derrame pleural ni neumotórax. Vasos mediastínicos de calibre y trayecto normales. Corazón de tamaño normal. No se observa derrame pericárdico. Linfonodos mediastínicos similares al examen anterior, todos menores de 10 mm.

IMPRESIÓN:
Enfermedad pulmonar multifocal, compatible con cuadro infeccioso. Por el antecedente de asma y el patrón migratorio, considerar en el diagnostico diferencial una eosinofilia pulmonar (Sd. De Churg Strauss).